Tomografía computada de tórax
Hallazgos: Árbol traqueo bronquial principal permeables. Parénquima pulmonar sin imágenes de condensación. Persiste un par de pequeños nódulos sólidos en relación a banda atelectásica subsegmentaria en el lóbulo inferior izquierdo, sin cambios respecto a estudio previo. Mínimo enfisema pulmonar centrolobulillar sin cambios. No se observan linfonodos mediastínicos mayores de 10 mm. Corazón de tamaño conservado. Pericardio sin alteraciones. Vasos mediastínicos de trayecto y calibre conservado. El tronco de la arteria pulmonar mide 24 mm de diámetro. Calcificaciones parietales aórticas y coronarias. No se observa derrame pleural. Esqueleto torácico sin evidencias de lesión destructiva. Reservorio de quimioterapia en región pectoral izquierda con extremo de catéter en vena cava superior.
Impresión diagnóstica: Nódulos pulmonares sin cambios respecto a examen previo. Ateromatosis aorto-coronaria.